TOMOGRAFÍA COMPUTADA DE TÓRAX

HALLAZGOS:
Examen técnicamente adecuado, con buena opacificación de la arteria pulmonar y sus ramas. No se observan defectos de llene en el árbol arterial pulmonar compatibles con trombos. Tronco de la arteria pulmonar de 28 mm de diámetro. No se identifican signos sugerentes sobrecarga ventricular derecha. Cámaras cardiacas de tamaño conservado, con relación VD/VI < 1. Grandes vasos mediastínicos sin alteraciones. Ateromatosis mixta difusa de aorta y vasos supraaórticos. No se observan linfonodos mediastínicos aumentados de tamaño. No se identifica derrame pleural ni pericárdico. Árbol traqueo-bronquial principal permeable. Moderado engrosamiento bronquial bilateral difuso. Pulmones hipoinsuflados, sin imágenes de condensación ni nódulos pulmonares mayores 5 mm de diámetro. Moderado enfisema centrolobulillar bilateral de predominio en ambos lóbulos superiores. En el esqueleto torácico no se evidencia lesiones traumáticas ni destructivas, destaca severa - Moderada escoliosis.

IMPRESIÓN DIAGNÓSTICA:
Examen sin evidencias de tromboembolismo pulmonar ni hallazgos sugerentes de neumonía. Moderado enfisema centrolobulillar bilateral. Ateromatosis mixta difusa aórtica y de vasos supraaórticos. Escoliosis tóraco-lumbar moderada - severa